Hallazgos:
Vía aérea central permeable. No se observan focos de condensación ni nódulos mayores de 3 mm. Finas bandas atelectásicas bibasales. Superficies pleurales sin alteraciones. Corazón de tamaño normal. No se observa derrame pericárdico. Grandes vasos mediastínicos de trayecto calibre normales. Tenue ateromatosis cálcica del arco aórtico. Carótidas comunes elongadas. No se observan adenopatías mediastínicas, hiliares, axilares. Linfonodos paracardíacos derechos, el mayor de 5 mm. No se observa lesiones óseas traumáticas ni infiltrativas evidentes. Cambios degenerativos multisegmentarios de la columna dorsal.

Impresión:
Ateromatosis aórtica.